Informe de TC de tórax

Descripción de hallazgos:
Árbol traqueo-bronquial principal permeable. Dilatación de bronquios subsegmentarios del segmento apical del lóbulo superior derecho, asociado a obstrucción por tapón mucoso y atelectasias lineales secundarias. Dilatación bronquial cilíndrica en el lóbulo inferior derecho con tapón mucoso en rama bronquial subsegmentaria. También se observa leve dilatación bronquial en el segmento medial del lóbulo medio. En el hemitórax izquierdo no se observan bronquiectasias. No se observan imágenes de condensación. Nódulo pulmonar de 2 mm en el segmento superior del lóbulo inferior derecho (imagen 169). Superficies pleurales y pericardio sin alteraciones. Corazón de tamaño normal. Grandes vasos mediastínicos de trayecto y calibre normales. Ateromatosis aortica leve. No se observan linfonodos mediastínicos aumentados de tamaño. Esqueleto torácico sin lesiones traumáticas ni infiltrativas evidentes.

Impresión:
Bronquiectasias derecha, mayores en el lóbulo superior e inferior. Pequeñas bandas atelectásicas en lóbulo superior derecho